TC DE TÓRAX

DESCRIPCIÓN DE HALLAZGOS:
Pulmones bien insuflados. Tráquea y vía aérea principal permeable. No se identifican imágenes sugerentes de focos de condensación ni nódulos evidentes. No se identifica derrame pleural ni neumotórax. Grandes vasos mediastínicos de configuración habitual. No se identifican linfonodos mediastínicos aumentados de tamaño. Aorta torácica de calibre normal. Engrosamiento parietal del esófago distal a nivel de la unión gastroesofagica, lo que produce dilatación del esófago proximal el que se encuentra con contenido líquido. Incidentalmente, se identifica pequeño nódulo hipovascular de 5 mm en el lóbulo tiroideo izquierdo.

IMPRESIÓN:
Engrosamiento parietal de la unión gastroesofágica de aspecto neoplasico. Nódulo tiroideo izquierdo que se sugiere estudiar con ecografía.